Informe de TC de tórax
Descripción de hallazgos: Examen técnicamente adecuado, con adecuada opacificación de la arteria pulmonar y ramas principales. No se identifica defectos de llene sugerentes de trombos en sus ramas principales. Tronco arterial pulmonar mide 30 mm, sin cambios significativos. Corazón de tamaño aumentado. Leve cantidad de derrame pericárdico. Aorta ascendente de calibre aumentado, mide 44 mm de diámetro mayor. Elongación y tortuosidad de la aorta torácica descendente. Ateromatosis calcificada aortocoronaria. No se observan linfonodos mediastínicos aumentados de tamaño. No se identifica derrame pleural significativo. Pequeñas calcificaciones pleurales a derecha. Árbol traqueo bronquial principal permeable, con discreto engrosamiento de las paredes bronquiales. Opacidad pulmonar mal delimitada en el vértice izquierdo, y pequeñas opacidades centrolobulillares en el lóbulo superior derecho, probablemente de grasa inflamatoria infecciosa. Engrosamiento de septos interlobulillares y del intersticio peribroncovascular de predominio basal, consistente con edema. Esqueleto torácico sin lesiones. Calcificación redondeada esplénica.
Impresión: Examen negativo para tromboembolismo pulmonar. Nódulos centrolobulillares asociado a áreas parcheadas de vidrio esmerilado y múltiples focos de relleno alveolar bilaterales, mas posiblemente de etiología inflamatoria-infecciosa. Signos de edema intersticial pulmonar. Leve derrame pericárdico. Cardiomegalia. Dilatación de la aorta ascendente. Ateromatosis aorto coronaria.